Hallazgos: Vía aérea principal permeables. No se observa focos de condensación. Algunos nódulos centrolobulillares asociados a imágenes e impactación mucosa en el segmento posterior del lóbulo superior derecho. Se observan tres nódulos pulmonares de aproximadamente 4 y 5 mm, adyacentes a esta zona (imagen 184). En el segmento apico posterior del lóbulo superior izquierdo se observan dos nódulos pulmonares de 3 mm aproximadamente (imágenes 107 y 114). Nódulo sólido en el segmento superior del lóbulo inferior derecho de 5 mm de diámetro (imagen 230). Superficies pleurales y pericardio sin alteraciones. Corazón de tamaño normal. Válvula mitral protésica. Grandes vasos mediastínicos de calibre y trayecto normales. Ateromatosis de arterias coronarias, arco aórtico y tronco braquiocefálico, no significativas. No se identifican adenopatías mediastínicas. Escasas imágenes enfisema centrolobulillar en el lóbulo inferior derecho. No se observa lesiones óseas traumáticas ni destructivas. Suturas de esternotomía bien alineadas continuas.
Impresión: Signos de bronquiolitis exudativa en el lóbulo superior derecho. Nódulos pulmonares bilaterales, de naturaleza inespecífica, algunos de ellos pudiesen corresponder a impactaciones mucosas. Leve enfisema. Ateromatosis aórtica y de arterias coronarias.